Descripción de hallazgos: Árbol tráqueo bronquial principal permeable. No se observa imágenes de condensación. Atelectasias subsegmentarias bibasales. No se observa nódulos de aspecto sospechoso. Mínimo vidrio esmerilado peribronquiolar en el segmento basal posterior del lóbulo inferior derecho, inespecífico. Pleura y pericardio sin alteraciones. Corazón de tamaño normal. Grandes vasos mediastínicos de trayecto y calibre conservados. Calcificaciones parietales aórticas. No se observa linfonodos mediastínicos aumentados de tamaño. Esqueleto torácico sin evidencias de lesiones óseas traumáticas ni destructivas evidentes.
Impresión: Ateromatosis aórtica.